Tomografía computada de tórax

Descripción de hallazgos:
Árbol traqueo-bronquial principal permeable. Leve engrosamiento difuso de las paredes bronquiales. No se observa nódulos pulmonares mayores de 4 mm. No se observan imágenes de condensación. No se observa derrame pleural. Corazón de tamaño normal. Mínimo líquido pericárdico. Grandes vasos mediastínicos de trayecto y calibre normales, permeables, Ateromatosis cálcica aórtica No se observa linfonodos mediastínicos aumentados de tamaño. Linfonodos hiliares derechos parcialmente calcificados. Esqueleto torácico sin lesiones traumáticas ni infiltrativas evidentes. Tiroides heterogénea, con nódulos hipodensos.

Impresión:
Ateromatosis aórtica. Nódulos tiroideos.